TC de tórax

Hallazgos:
Árbol tráqueo-bronquial principal permeable. Grandes vasos mediastínicos de trayecto y calibre normal. En el mediastino anterior lateralizado a derecha se observa una masa de aprox. 47 x 28 mm, de bordes bien definidos, con calcificaciones centrales, que se extiende desde el nivel del origen de la vena cava superior hasta la aurícula derecha a caudal, contactando el pericardio y la aorta, sin poder determinar un plano de clivaje entre la masa y dichas estructuras. Pulmones bien insuflados, sin sombras de condensación ni nódulos. No se observa derrame pleural. No se observa linfonodos mediastínicos aumentados de tamaño. Corazón de tamaño normal. Vesícula biliar con contenido heterogéneo que puede corresponder a barro biliar o litiasis.

Impresión diagnóstica:
Masa mediastínica anterior, compatible con timoma (B o C , por la presencia de calcificaciones y por la eventual invasión del pericardio respectivamente).